TC de tórax
Hallazgos: Árbol traqueo-bronquial principal permeable. Pulmones adecuadamente insuflados, sin imágenes de condensación. Imágenes de dilatación bronquial a impactación mucosa parcialmente calcificada en el segmento posterior del lóbulo superior derecho sin cambios significativos al comparar con estudio previo. No se observan nódulos sospechosos. Superficies pleurales y pericardio sin alteraciones. Corazón de tamaño normal. Grandes vasos mediastínicos de trayecto y calibre normales. Dilatación de arterias bronquiales. No se observan linfonodos mediastínicos aumentados de tamaño. Esqueleto torácico sin lesiones infiltrativas o destructivas evidentes.
Impresión: Impactación mucosa y dilatación bronquial superior derecha. No se observan hallazgos sugerentes de diseminación en el tórax